Informe de TC de tórax

Hallazgos:
Hígado levemente aumentado de tamaño, de forma conservada y con una pequeña imagen hipodensa de 10 mm en el segmento IV. Via biliar fina. Vesícula poco distendida, de pared fina. Páncreas, glándulas suprarrenales y riñones de forma y tamaño normales. No observo signos de hidronefrosis ni de nefrolitiasis. Bazo aumentado de tamaño, mide 23 cm de longitud y se realza en forma heterogénea. Múltiples adenopatías que forman conglomerados a nivel de tronco celíaco y raíz del mesenterio, este último el de mayor tamaño, alcanza aproximadamente 13 cm. También hay múltiples adenopatías retroperitoneales periaórticas, iliacas e inguinales bilaterales. Vejiga no distendida con sonda Foley. Moderada ascitis. Estómago poco distendido. Intestino delgado y colon de calibre normal. Venas porta y esplénicas permeables de calibre conservado. La vena mesentérica superior se observa colapsada en su paso dentro del conglomerado de adenopatías de la raíz del mesenterio, permeable en sus ramas periféricas.

Impresión:
Gran esplenomegalia asociada a múltiples adenopatias mesentéricas y retroperitoneales y leve hepatomegalia, compatible con trastorno linfoproliferativo. Moderada ascitis. Pequeña lesión focal hepática que puede ser de origen quístico. Estenosis u oclusión de la vena mesentérica superior por la masa de la raíz del mesenterio.